TC DE TÓRAX
DESCRIPCIÓN DE HALLAZGOS: Árbol traqueo-bronquial principal permeable. Pulmones adecuadamente insuflados, sin imágenes de condensación. No se observa nódulos pulmonares sospechosos. Banda atelectásica del segmento medial del lóbulo medio. Superficies pleurales y pericardio sin alteraciones. Corazón de tamaño normal. Grandes vasos mediastínicos de trayecto y calibre normales. No se observa linfonodos mediastínicos aumentados de tamaño. Adenopatía axilar derecha de 18 mm. Linfonodos infratiroideos levemente aumentados de tamaño. Glándula tiroides aumentada de tamaño en forma difusa. Implantes mamarios bilaterales. No se observa lesiones óseas destructivas.
IMPRESIÓN: Bocio difuso. Adenopatía axilar derecha, inespecífica. Resto del examen sin hallazgos patológicos.